TC de tórax
Descripción de hallazgos: Examen técnicamente adecuado, con buena opacificación de la arteria pulmonar y sus ramas, las cuales se observan tortuosas. En las ramas segmentarias basales posteriores y laterales del lóbulo inferior derecho se observan defectos de llene parciales excéntricos, sugerentes con trombos. Dilatación del tronco de la arteria pulmonar, mide 36 mm de diámetro. Las ramas arteriales pulmonares distales se observan tortuosas. Cardiomegalia a expensa de dilatación de las cámaras derechas. Resto de los grandes vasos mediastínicos de trayecto y calibre normales. Leve derrame pericárdico, sin cambios. No se observan derrame pleural ni neumotórax. Árbol traqueo-bronquial principal permeable. Signos de fibrosis pulmonar caracterizados por extensas áreas de engrosamiento reticular, quistes subpleurales y bronquiectasias por tracción bilaterales, sin variaciones significativas. Enfisema paraseptal bilateral sustancial. Patrón en mosaico con áreas en vidrio esmerilado y otras áreas de menor atenuación, sin cambios. Nódulos sólidos en segmento posterior del lóbulo superior derecho y segmento basal lateral del lóbulo inferior izquierdo, sin variaciones. Esqueleto torácico sin lesiones traumáticas ni infiltrativas evidentes.
Impresión: Signos de tromboembolismo pulmonar de aspecto crónico de ramas segmentarias basales derechas asociado a signos de hipertensión pulmonar. Leve derrame pericárdico. Fibrosis pulmonar sin variaciones. Enfisema pulmonar bilateral. Nódulos pulmonares sin cambios.